Informe de TC de tórax
Descripción de hallazgos: Árbol traqueo -bronquial principal permeable. Traqueostomía bien ubicada. Pulmones hipoinsuflados. No se identifican imágenes categóricas de condensación ni nódulos sospechosos Atelectasia casi completa del lóbulo inferior derecho. Atelectasias subsegmentarias en segmento posterior del lóbulo superior derecho, lóbulo medio, língula y lóbulo inferior izquierdo. Leve engrosamiento septal liso, de aspecto congestivo. Leve a moderado derrame pleural derecho y mínimo derrame izquierdo. Corazón aumentado de tamaño. Leve derrame pericárdico. Cambios postquirúrgicos de reemplazo valvular aórtico, valvular mitral y de aorta torácica ascendente. No se observa extravasación del medio contraste o pseudoaneurismas adyacentes a los sitios de anastomosis ni peri protésicos. Restantes segmentos de la aorta torácica de calibre conservado, con escasas placas calcificadas parietales. Cambios postquirúrgicos de revascularización miocárdica, con puentes desde ambas mamarias internas y puentes aórticos a circunfleja y DA. Tronco de la arteria pulmonar de calibre normal. No identifico linfonodos mediastínicos mayores de 10 mm. Aumento de atenuación de aspecto inflamatorio en mediastino anterior y de las partes blandas preesternales, posiblemente en contexto postquirúrgico reciente. No se observan signos de neumomediastino ni colecciones significativas en mediastino, periaórticas ni en la pared torácica. Suturas metálicas esternotomía en línea media. Vías venosas centrales yugular derecha e izquierda, con extremos distales en vena cava superior y unión cavo atrial respectivamente. Electrodos estimulación pericárdica. Sonda enteral cursando por esófago, con extremo distal infradiafragmático.
Impresión: Cambios postquirúrgicos de reemplazo valvular aórtico y mitral, de aorta ascendente y revascularización miocárdica. Condensación de aspecto atelectásico lobar inferior derecha. Signos de congestión pulmonar. Moderado derrame pleural derecho y leve izquierdo. Derrame pericárdico leve.